Tomografía computada de tórax

Hallazgos:
Examen técnicamente adecuado, con buena opacificación de la arteria pulmonar y sus ramas principales y segmentarias. Múltiples defectos de llene predominantemente centrales que no comprometen en ninguna todo el lumen vascular, compatibles con trombosis, localizados de forma bilateral que compromete desde el origen de todas las arterias segmentarias y con extensión a las ramas subsegmentarias, con predominio en las ramas segmentarias basales. Tronco de la arteria pulmonar de 22 mm de diámetro. Corazón de tamaño conservado, con signos de sobrecarga ventricular derecha. Aorta permeable y de calibre conservado. No se identifican linfonodos mediastínicos, hiliares ni axilares de tamaño aumentado. Superficies pleurales y pericardio sin alteraciones. Tráquea y bronquios principales permeables. En el parénquima pulmonar no se identifican focos de condensación ni nódulos. Cambios degenerativos dorsales. Calcificación localizada en el centro del núcleo del disco intervertebral entre T10 y 11.

Impresión diagnóstica:
Tromboembolismo pulmonar extenso bilateral con compromiso difuso de todas las ramas segmentarias, asociado a sobrecarga cardiaca derecha.